TC de tórax
Hallazgos: Examen técnicamente adecuado, con buena opacificación de la arteria pulmonar y sus ramas principales, lobares y segmentarias, sin identificar defectos de llene compatibles con trombos. Tronco de la arteria pulmonar de 23 mm de diámetro. Arteria vertebral izquierda se origina directamente del arco aórtico, se observa permeable. Cámaras cardiacas de tamaño conservado, con relación VD/VI < 1. Leve cantidad de derrame pericárdico. Linfonodos pericardiofrénicos de hasta 8 mm. No se observa derrame pleural ni neumotórax. Árbol traqueo-bronquial principal permeable. Cambios hipoventilatorios bibasales.No se identifican focos de condensación ni masas pulmonares. Linfoadenopatía axilar derecha de 2cm en el eje corto.
Impresión: Examen sin evidencias de tromboembolismo pulmonar. Derrame pericárdico. Cambios hipoventilatorios bibasales.